Informe de TC de tórax

Hallazgos:
Tráquea y bronquio principal izquierdo permeables. Se observa contenido en bronquio principal derecho. Tubo endotraqueal con su extremo distal a 38 mm de la carina. Condensaciones en segmentos posterior del LSD, lateral de la língula y casi la totalidad de ambos lóbulos inferiores. Septos engrosados en ambos lóbulos superiores asociado a opacidades en vidrio esmerilado en posición declive, sugerentes de edema intersticial. No se observa derrame pleural. Dilatación de la aorta ascendente de hasta 65 mm de diámetro, visualizando disección desde su raíz hasta el origen de la subclavia izquierda aproximadamente, con extensión hacia el tronco braquiocefálico y carótida común derechas y porción proximal de la subclavia izquierda. La arteria carótida común izquierda impresiona originarse del lumen falso, con flujo laminar hacia distal. Arterias vertebrales permeables. La arteria vertebral izquierda se origina del lumen falso. En la porción proximal de la aorta ascendente se observa un aneurisma de 50 x 43 x 41 mm y un cuello de 17 mm aproximadamente, con trombosis parcial de sus paredes y placas calcificadas periféricas. No se observan signos de rotura. Se comunica al lumen verdadero. Algunas adenopatías subcarinales de hasta 12 mm.. Corazón aumentado de de tamaño.No hay derrame pericardico. Numerosos quistes renales bilaterales de aspecto simple de hasta 85 mm a izquierda. Calculo no obstructivo de 7 mm a izquierda.

Impresión:
Disección de la aorta ascendente tipo A de Stanford con extensión a tronco braquiocefálico y carótida común derechas y porción proximal de la subclavia izquierda. Origen de la arteria carótida común izquierda del lumen falso, con signos de obstrucción. Aneurisma sacular de la aorta descendente según lo descrito, sin signos de rotura. Condensaciones de casi la totalidad de ambos lóbulos inferiores y segmentos posterior del LSD y lateral de la língula asociado a contenido en bronquio fuente derecho. Considerar aspiración. Signos de edema intersticial pulmonar. Cardiomegalia.